HALLAZGOS: Arbol traqueobronquial principal permeable. No se observan imágenes de condensación ni nódulos pulmonares mayores a 3 mm. Cámaras cardiacas de tamaño normal. No se observa flujo en vena yugular y tronco venoso braquiocefalico izquierdo, con abundante circulación colateral hacia vena cava superior. No se observan linfonodos mediastínicos aumentados de tamaño. Esqueleto torácico sin lesiones. Reservorio de quimioterapia en region pectoral izquierda. Su cateter se observa ingresando a vena subclavia y no es posible seguir su trayecto hacia distal.
IMPRESIÓN DIAGNÓSTICA: Sin evidencias de diseminación intratorácica de su enfermedad de base. Trombosis venosa crónica de tronco venoso braquiocefálico izquierdo y yugular interna.